Tomografía computada de tórax
Hallazgos: Árbol tráqueo-bronquial principal permeable. Grandes vasos mediastínicos de trayecto y calibre normal. Placas de ateroma calcificadas aórticas. Pulmones sin imágenes de condensación. Nódulos de 10 y 7 mm en el segmento apical del lóbulo superior derecho, nódulo de 5 mm en superior LII, todos ellos de mayor tamaño respecto a estudio previo. Atelectasia subsegmentaria basal izquierda. Derrame pleural izquierdo leve, de menor cuantía. Linfonodos mediastínicos de tamaño normal. Corazón de tamaño normal. Leve aumento de tamaño de linfonodo axilar izquierdo.
Impresión diagnóstica: Nódulos pulmonares sugerentes de implantes secundarios, de mayor tamaño que en estudio anterior. Derrame pleural izquierdo leve. Ateromatosis aórtica.